Informe de TC de tórax
Hallazgos: La aorta se origina como es habitual del ventrículo izquierdo. La aorta ascendente, arco aórtico y aorta descendente son de calibre y trayecto conservado, sin defectos de llene, sin imágenes sugerentes de hematoma intramural, ni imágenes sugerentes de disección. Escasas placas calcificadas en el arco aórtico y tercio proximal de la arteria subclavia izquierda. La aorta ascendente, mide hasta 32 mm. Troncos supraaórticos de calibre y trayecto conservado. Arteria pulmonar de calibre conservado, permeable. El tronco mide hasta 28 mm. Corazón de tamaño normal. No se observan derrame pericárdico. No se observan linfonodos mediastínicos mayores de 10 mm de diámetro menor. Superficies pleurales sin alteraciones. Árbol traqueobronquial principal permeable. Pequeña atelectasia lineal basal derecha. Pulmones adecuadamente insuflados, sin foco de condensación. No se observan nódulos mayores de 4 mm de diámetro. Porciones visibles del esqueleto torácico sin lesiones traumáticas ni destructivas evidentes. Nódulos mamarios derecha de 11 y 13 mm. Hígado de forma, tamaño y densidad normales. No se observan lesiones focales en las porciones visibles del hígado. Defecto de llene de la vena hepática derecha. Las venas hepáticas media e izquierda, y vena porta, presentan adecuado contraste. Dilatación de la vía biliar extrahepática, sin factor obstructivo evidente. Mide hasta 9 mm Ambos riñones disminuidos de tamaño, con múltiples cicatrices y adelgazamiento del grosor de su parénquima.
Impresión diagnóstica: Examen sin evidencia de disección aórtica torácica. Signos sugerentes de trombosis de la vena hepática derecha. Signos de daño renal crónico. Nódulos mamarios derechos